INFORME DE TC DE TÓRAX
ANTECEDENTES: Sospecha de tromboembolismo pulmonar.
HALLAZGOS: Contraste subóptimo de la arteria pulmonar y sus ramas. En estas condiciones, se observa dilatación y contenido hipodenso en la rama para el lóbulo medio, compatible con trombo, con extensión a las ramas segmentarias. El tronco arterial pulmonar es de calibre normal, mide 27 mm. Corazón de levemente aumentado de tamaño, por leve dilatación de las cámaras izquierdas. No se observa derrame pericárdico. No se observa adenopatías. Derrame pleural laminar derecho. Vía aérea principal permeable. Foco de vidrio esmerilado triangular de base pleural en el segmento lateral del lóbulo medio. Bandas atelectásicas bibasales. No se identifica nódulos sospechosos. Esqueleto torácico sin lesiones destructivas.
IMPRESIÓN: Tromboembolismo pulmonar del lóbulo medio, sin signos de sobrecarga ventricular derecha. Foco de vidrio esmerilado del lóbulo medio compatible con infarto - hemorragia pulmonar. Derrame pleural laminar derecho.